TC de tórax
Antecedentes: Tromboembolismo pulmonar antiguo, sospecha de neumoconiosis, minero del carbón.
Descripción de hallazgos: Adecuado contraste de la arteria pulmonar y sus ramas. No se observa defectos de llenado sugerentes de trombos de tipo agudo ni crónico categóricos. El tronco arterial pulmonar de calibre normal. Corazón de tamaño aumentado por dilatación del VI leve. No se observa derrame pericárdico. No se identifican adenopatías. Linfonodos hiliares izquierdos calcificados. Aorta torácica permeable, con dilatación de la porción ascendente, mide 40 mm. Dilatación de arterias bronquiales hasta 3 mm. No hay representación de la vena yugular interna derecha y la izquierda es pequeña, con algunas colaterales venosas en la pared torácica superior, lo que puede reflejar secuelas de trombosis. No se observa derrame pleural. Vía aérea principal permeable. Distorsión de arquitectura pulmonar, caracterizada por algunas bandas parenquimatosas gruesas en el lóbulo superior izquierdo y lóbulos inferiores, que determinan algunas bronquiolectasias por tracción. No se observa panalización ni micronódulos. Focos de condensación en el segmento posterior del lóbulo superior derecho, asociado a vidrio esmerilado que se extiende a los demás segmentos de dicho lóbulo. Quistes aéreos pulmonar de pared fina en el lóbulo inferior derecho subpleural y en el lóbulo inferior izquierdo central, este último de 14 mm. Sin lesiones óseas de carácter destructivo. Calcificación del ligamento longitudinal anterior vertebral.
Impresión diagnóstica: Sin evidencia tromboembolismo pulmonar. Foco de condensación y vidrio esmerilado en el lóbulo superior derecho. Dilatación ventricular izquierda. Dilatación aorta ascendente y de arterias bronquiales Cambios de aspecto secuelar pulmonares bilaterales.